TC de tórax

Hallazgos:
Vía aérea principal permeable. No se observan imágenes de condensación. Nódulo en vidrio esmerilado de 5 mm en LSD sin cambios respecto a examen previo. Nódulo en vidrio esmerilado 3mm segmento anterior LSD sin cambios. Nòdulo 3 mm en segmento apicoposterior del LSI sin cambios. Engrosamiento pleural basal derecho sin cambios. Nódulos calcificados pulmonares derechos, benignos. No se observa derrame pleural ni neumotórax. Grandes vasos mediastínicos de trayecto y calibre normales. Placas calcicas escasas en arco aòrtico. Corazón de tamaño normal. No se observa linfonodos mediastínicos mayores de 10 mm.

Impresión diagnóstica:
Pequeños nódulos pulmonares de naturaleza indeterminada sin variaciones significativas respecto a examen previo. Ateromatosis de la aórta.